Informe de TC de tórax

Descripción de hallazgos:
Árbol tráqueo-bronquial principal permeable. Foco de condensación en el lóbulo superior izquierdo, comprometiendo fundamentalmente el segmento anterior. Los bronquios segmentario y subsegmentarios de este lóbulo tienen sus lúmenes ocupados por secreciones. Foco de condensación en el lóbulo inferior izquierdo, comprometiendo fundamentalmente segmentos basales posterior y lateral. Foco de condensación pequeño en el segmento basal posterior del lóbulo inferior derecho. Densidades centrolobulillares con morfología en “arbol en brote” en el parénquima pulmonar adyacente a los focos de condensación. Grandes vasos mediastínicos de trayecto y calibre normal. No se observa derrame pleural. No se observa linfonodos mediastínicos aumentados de tamaño. Corazón de tamaño normal. Derrame pericárdico laminar Linea venosa en vena cava superior.

Impresión diagnóstica:
Imagen compatible con neumonia multifocal, sin atributos de especificidad Derrame pericárdico laminar.